Descripción de hallazgos: Árbol traqueo-bronquial principal permeable. Tubo traqueal insinuado a bronquio fuente derecho. No se observa imágenes de condensación ni nódulos sospechosos. Derrame pleural leve bilateral asociado a atelectasias pasivas. Corazón de tamaño normal. Leve derrame pericárdico. Leve aumento de la atenuación del tejido adiposo mediastínico en el contexto de postoperatario reciente de cirugía de revascularización miocárdica (4 bypass) Escaso neumomediastino y enfisema de partes blandas de la pared torácica anterior también de causa postquirúrgica. Suturas metálicas de esternotomía continuas. Tres drenajes ingresando por epigastrio (dos pleurales y uno mediastínico) Catéter venoso central yugular derecho con su extremo distal en vena cava superior. Resto del examen sin nuevos hallazgos ni cambios respecto al examen previo.
Impresión diagnóstica: Leve derrame pleural bilateral y atelectasias pasivas secundarias. Leve derrame pericárdico. Escaso neumomediastino, aumento de la atenuación del tejido adiposo mediastínico y enfisema de partes blandas de pared torácica anterior, posiblemente postquirúrgicas (bypass reciente). Tubo traqueal insinuado a bronquio derecho.